Hallazgos:
Árbol tráqueo-bronquial principal permeable. Masa en el LID de aspecto neoplásico que mide 8,1 x 7,1 x 4,8 cm, que impresiona presentar un componente endobronquial intrabronquial que determina atelectasia completa del lóbulo inferior y parcial del lóbulo medio. Los límites de esta lesión se confunden con el pulmón atelectásico y la mucosidad bronquial. Contacta con la superficie mediastínica paravertebral, sin evidentes signos de invasión. La arteria para el lóbulo inferior del lóbulo medio se observan bien definidos. No hay signos de invasión de estructuras venosas. Derrame pleural derecho leve. No se observan engrosamientos nodulares de la pleura. Bandas densas cicatriciales apicales derechas. No se observan nódulos sospechosos en el resto del parénquima. Enfisema centrolobulillar y paraseptal, mayor en lóbulos superiores. Grandes vasos mediastínicos de trayecto y calibre normal. Ateromatosis con calcificaciones parietales en vasos supraaórticos, arco aórtico, aorta descendente y coronarias. Úlcera aterosclerótica en el cayado con leve dilatación. A este nivel la aorta mide 34 mm. En ganglios subcarinal aumentado de tamaño, mide 15 mm. Adenopatía hiliar derecha también de 15 mm. Corazón de tamaño normal. No se observa derrame pericárdico. No se observa lesiones infiltrativas del esqueleto óseo.

Impresión:
Masa en el lóbulo inferior derecho de aspecto neoplásico con compromiso endobronquial. Atelectasia completa del lóbulo inferior derecho y parcial del lóbulo medio secundaria. Adenopatías subcarinal e hiliar derecha. Derrame pleural derecho leve. Enfisema pulmonar.